TC de tórax
Hallazgos: Árbol traqueo-bronquial principal permeable. No se observan focos de condensación. Nódulo del lóbulo superior derecho de 6 mm (imagen 61). Nódulo del lóbulo superior derecho de 7 mm (imagen 68). Nódulo de 5 mm del lóbulo inferior derecho (imagen 99). Nódulo del lóbulo inferior izquierdo de 5 mm (imagen 96). Estos nódulos descritos al igual que otros de menor tamaño permanecen estables, y no se han agregado nuevos nódulos respecto a estudio precedente. Corazón de tamaño normal. No se observa derrame pericárdico. Grandes vasos mediastínicos sin variación. No se observa engrosamiento ni derrame pleural. No se observan linfonodos hiliares ni mediastínicos aumentados de tamaño. Catéter subcutáneo supraclavicular izquierdo con su extremo distal en vena cava superior. Esqueleto torácico sin evidencias de lesión traumática ni destructiva.
Impresión diagnóstica: Nódulos pulmonares estables en tamaño.